Informe de TC de tórax

Hallazgos:
Tráquea y bronquios principales permeables. Ascenso del hemidiafragma izquierdo con atelectasia pasiva parcial del lóbulo inferior, sin variaciones significativas. No se observan imágenes de condensación. Atelectasias subsegmentarias en lóbulo medio y língula. Numerosos nódulos pulmonares bilaterales, la mayoría de mayor tamaño que en examen de Junio del 2013, a modo de ejemplo, uno del segmento basal anterior del lóbulo inferior derecho mide 6 mm (previamente medía 4 mm), uno del segmento apical del LSD mide 4,4 mm (medía 2,5 mm), uno del LM mide 4,9 mm (media 3 mm), uno del segmento basal anterior del LID mide 6.8 mm (media 5,4 mm), uno del LII mide 5,8 mm (media 3,8 mm). No se observa derrame pleural ni neumotórax. Grandes vasos mediastínicos de calibre normal, con placas de ateroma parietales aórticas calcificadas. No se observa representación de la vena yugular interna izquierda. No se observa contraste en el lumen del tronco venoso braquiocefálico izquierdo., el cual avanza a vena cava superior y sistema acigos a través de numerosos vasos colaterales. Corazón de tamaño normal. Calcificaciones en las arterias coronarias. Linfonodos mediastínicos de tamaño normal. Aumento de tamaño de la glándula tiroides, con algunos nódulos heterogéneos en el lóbulo izquierdo, el mayor de 15 mm.

Impresión:
Nódulos pulmonares bilaterales compatibles con implantes secundarios, de mayor tamaño que en examen previo. Signos de trombosis crónica de vena yugular interna izquierda.y tronco venoso braquiocefálico Ateromatosis cálcica aórtica y de arterias coronarias. Parálisis diafragmática izquierda. Nódulos tiroideos izquierdos.